Hallazgos: Tráquea y bronquios permeables, de calibre conservado. Parénquima pulmonar de estructura normal, sin nódulos ni focos de condensación. Opacidades de aspecto residual en los ápices pulmonares. Grandes vasos de trayecto y calibre conservado. Placas de ateroma calcificada en el cayado aórtico. Corazón de tamaño normal. Linfonodos hiliares y mediastínicos sin alteraciones.
Impresión diagnóstica: Aterosclerosis aórtica.